TOMOGRAFÍA COMPUTADA DE TÓRAX

HALLAZGOS:
Vía aérea principal permeable. No se identifica focos de condensación. Los nódulos pulmonares presentan escasas variaciones al comparar con estudio previo con diferencias no mayores de 1 mm. A derecha el nódulo de mayor tamaño que medía 21 mm estudio previo no presenta variaciones. Un nódulo adyacente que medía 11 mm actualmente mide 12 mm (imagen 208). En el lado izquierdo la lesión de mayor tamaño no presenta cambios significativos, mide 31 mm en el eje mayor (imagen 115). El resto de los nódulos pulmonares también permanecen estables. Cambios cicatriciales y lesiones quísticas sin variaciones. No se observa derrame pleural ni neumotórax. Corazón de tamaño normal. Grandes vasos mediastínicos de calibre y trayecto normales. Reservorio de quimioterapia sobre músculo pectoral mayor izquierdo, catéter con extremo distal en vena cava superior. No se observa linfonodos mediastínicos aumentados de tamaño. Lesión nodular de partes blandas en la región pectoral izquierda de menor tamaño y de contornos mal delimitados, actualmente mide 13 mm. Esqueleto torácico sin lesiones traumáticas ni infiltrativas evidentes.

IMPRESIÓN:
Control de nódulos pulmonares, con mínimos cambios al comparar con estudio previo. Disminución de tamaño del nódulo pectoral izquierdo.